Hallazgos: Traquea y bronquios principales permeables. Campos pulmonares bien expandidos . No hay condensaciones. No hay signos de enfermedad de vía aérea pequeña. Se observa derrame pleural de moderada cuantía en forma bilateral . Corazón de tamaño aumentado de tamaño . No hay derrame pericardio . Arteria pulmonar aumentada de calibre mide 3,6 cm de diámetro en el tronco . Aorta alongada con calcificaciones en su cayado. Via venosa central derecha ingresando por subclavia con extremo distal en vena cava superior.
Impresión diagnóstica: Derrame pleural bilateral de moderada cuantía asociado a cardiomegalia y aumento de calibre de la arteria pulmonar , probablemente en contexto de cardiopatia congestiva.